Informe de TC de tórax

Hallazgos:
Árbol traqueo-bronquial principal permeable. Pulmones adecuadamente insuflados, sin imágenes de condensación ni nódulos. Superficies pleurales y pericardio sin alteraciones. Grandes vasos mediastínicos sin alteraciones. Corazón de tamaño normal. Leve aumento de tamaño de linfonodos mediastínicos de la ventana aorto-pulmonar e hiliares izquierdos. Esqueleto torácico sin lesiones.

Impresión:
Leve aumento de tamaño de linfonodos mediastínicos de la ventana aorto-pulmonar e hiliares izquierdos. Resto del examen sin hallazgos patológicos.